Hallazgos: Traquea y bronquios principales permeables. Campos pulmonares bien expandidos . No hay condensaciones. No se observa derrame pleural. Corazón de tamaño normal. No hay derrame pericardio . Defectos de llene en arterias pulmonares derecha e izquierdas para lóbulos superiores e inferiores. Arteria pulmonar con un diametro mayor de 2,3 cm .
Impresión: Embolia pulmonar bilateral.